Informe de TC de tórax
Descripción de hallazgos: Artefacto por movimiento respiratorio, mayor en las bases, que disminuye la calidad de imagen. Vía aérea principal permeable. Pequeño traqueocele posterolateral derecho. No se observa focos de condensación. Bandas parenquimatosas gruesas asociadas a leve dilatación bronquial y bronquiolar central en los lóbulos superiores. Otras bandas parenquimatosa finas de aspecto atelectásico en los lóbulos inferiores. No se observa nódulos pulmonares de carácter sospechoso ni derrame pleural. El tronco arterial pulmonar mide 28 mm. Aorta de calibre normal, con escasas calcificaciones parietales en el arco y en el tronco arterial braquiocefálico derecho. Corazón de tamaño normal. Mínima cantidad de líquido pericárdico. Calcificaciones en los velos de la válvula aórtica. No se observaron adenopatías. Disminución difusa de la densidad hepática, compatible con esteatosis. Calcificaciones puntiformes hepáticas y esplénicas, inespecíficas. Disminución de altura y esclerosis de los cuerpos vertebrales T5, T7 a T11 y L1, con preservación del muro posterior vertebral. Fractura no desplazada con signos de consolidación en evolución del cuarto arco costal anterior derecho, próximo a la unión costocondral. Otra imagen similar en el séptimo arco costal anterior izquierdo.
Impresión: Sin evidencia de neumonía. Leve ateromatosis aórtica. Fracturas vertebrales y costales. Bandas parenquimatosas en lóbulos superiores, inespecíficas.